INFORME DE TC DE TÓRAX
HALLAZGOS: Artefacto por movimiento respiratorio. Buena opacificación de la arteria pulmonar y sus ramas. No se observa defectos de llene en el árbol arterial pulmonar compatibles con trombos. Tronco de la arteria pulmonar de 23 mm de diámetro. Cámaras cardiacas de tamaño conservado, con relación VD/VI menor a 1. No se observa derrame pericardico. Árbol traqueo-bronquial principal permeable. Ascenso del hemidiafragma derecho. Atelectasia basal derecha. Áreas de reticulo subpleural y bronquioloectasias por tracción, mayor en bases pulmonares. Enfisema paraseptal y centrolobulillar de predominio en lóbulos superiores. Masa sólida que mide 61 mm x 29 mm x 47 mm en sus diámetros anteroposterior, transverso y longitudinal, ubicada en el segmento lingular, de base pleural y realce heterogéneo. Nódulos sólidos bilaterales de distribución aleatoria predominantemente periférica, el mayor de 29 mm en el segmento medial del lóbulo medio (imagen 185) y otro de 19 mm en el segmento basal posterior del LII. Derrame pleural izquierdo leve. Ateromatosis aortica y coronaria. Arterias bronquiales dilatadas bilaterales hasta 4 mm. Masa de partes blandas cervical inferior derecha de 36 x 50 mm que genera estenosis compresiva de la vena yugular derecha y de los vasos subclavios derechos, que se encuentran permeables. Adenopatías cervicales inferiores izquierdas, mediastínicas subcarinales, periesofágicas izquierdas y prevasculares, dispuestas en un conglomerado en la región paraaórtica, con áreas hipodensas de aspecto necrótico, de aproximadamente 43 x 35 mm. Adenopatías hiliares bilaterales de hasta 21 mm a izquierda. Lesión lítica de bordes escleróticos de 13 mm en cabeza humeral derecha, de aspecto no agresivo. Hernia hiatal por deslizamiento.
IMPRESIÓN DIAGNÓSTICA: Examen sin evidencias de tromboembolismo pulmonar. Masa pulmonar izquierda de aspecto neoplásico y nódulos pulmonares bilaterales compatibles con implantes secundarios. Adenopatías hiliares, mediastínicas y cervicales inferiores. Enfisema asociado a fibrosis pulmonar. Dilatación de arterias bronquiales. Derrame pleural izquierdo leve. Atelectasia basal derecha. Hernia hiatal por deslizamiento. Ateromatosis aortocoronaria.